Informe de TC de tórax

Hallazgos:
Examen técnicamente adecuado, con buena opacificación de la arteria pulmonar y sus ramas. No se observan defectos de llene en el árbol arterial pulmonar compatibles con trombos. Tronco de arteria pulmonar de 27 mm de diámetro. Cardiomegalia a expensas de cavidades izquierdas, con relación VD/VI menor a 1. Reflujo del medio de contraste hacia la vena cava inferior y venas hepáticas. Calcificaciones coronarias. Grandes vasos mediastínicos sin alteraciones. Ateromatosis del arco aórtico y aorta descendente, con escasas calcificaciones. No se identifican adenopatías mediastínicas. Árbol traqueo-bronquial principal permeable. Atelectasia del segmento anterior del lóbulo superior izquierdo y de la língula. No se identifican nódulos sospechosos de malignidad. Lleve derrame pleural izquierdo, Foco de condensaciónen el segmentos basal posterior y basal lateral del lóbulo inferior izquierdo. Pericardio fino. Esqueleto torácico sin lesiones traumáticas ni destructivas.

Impresión:
Examen negativo para tromboembolismo pulmonar. Foco de condensación en el lóbulo inferior izquierdo. Leve derrame pleural izquierdo . Ateromatosis aortoilíaca.